Hallazgos:
Examen técnicamente adecuado, con buena opacificación de la arteria pulmonar y sus ramas. No se observan defectos de llene en el árbol arterial pulmonar compatibles con trombos. Tronco de la arteria pulmonar de 23 mm de diámetro. Cámaras cardiacas aumentadas de tamaño, con relación VD/VI < 1. No se observa derrame pericárdico. Calcificaciones en arteria coronarias y planos valvulares. Grandes vasos mediastínicos de trayecto calibre conservado. Placas ateromatosas calcificadas aórticas y de vasos supraaórticos. No se observan linfonodos mediastínicos aumentados de tamaño. Derrame pleural laminar a izquierda. Árbol traqueo-bronquial principal permeable. Pulmones sin imágenes de condensación ni nódulos sospechosos. Tenues áreas de vidrio esmerilado y engrosamiento del intersticio peribroncovascular en forma bilateral. Cambios degenerativos de la columna dorsal. Alambres de esternotomía continuos. Clips de revascularización miocárdica.

Impresión diagnóstica:
Examen sin evidencias de tromboembolismo pulmonar. Algunos signos de congestión pulmonar. Derrame pleural laminar izquierdo. Cardiomegalia. Ateromatosis aórtica y coronaria.